INFORME DE TC DE TÓRAX

HALLAZGOS:
Examen técnicamente adecuado, con buena opacificación de la arteria pulmonar y sus ramas. No se observan defectos de llene en el árbol arterial pulmonar compatibles con trombos. Tronco de la arteria pulmonar de 25 mm de diámetro. Cámaras cardiacas de tamaño conservado, con relación VD/VI < 1. Grandes vasos mediastínicos sin alteraciones. Placa parietal calcificada en arco aórtico. Diminución de tamaño las adenopatías mediastínicas e hiliares descritas en estudio previo. Mínimo derrame pericárdico. No se observa derrame pleural. Árbol traqueo-bronquial principal permeable. Disminución de tamaño las extensas áreas en vidrio esmerilado panlobares. Leve aumento de tamaño de las condensaciones en los segmentos basales posteriores de los lóbulos inferiores con disminución del vidrio esmerilado circundante. Bandas parenquimatosas asociadas a dilatación bronquial en el lóbulo superior izquierdo, sin cambios. Esqueleto torácico sin lesiones de aspecto agresivo. Incidentalmente se identifican imágenes densas en la vesícula sugerentes de cálculos.

IMPRESIÓN:
Examen sin evidencias de tromboembolismo pulmonar. Disminución de tamaño de las áreas en vidrio esmerilado con aumento de extensión de condensaciones basales. Colelitiasis.